Tomografía computada de tórax
Hallazgos: Árbol traqueobronquial principal permeable. No se observa focos de condensación ni nódulos sospechosos. Tenue retículo subpleural en LM, língula y aspecto posterior y diafragmático de lóbulos inferiores, asociado a algunas bronquielectasias por tracción. No se observa derrame pleural. Leve dilatación de la AI. Calcificaciones en plano valvular aórtico y en, menor grado, mitral donde se asocia a engrosamiento de los velos. Calcificaciones coronarias. Moderado derrame pericárdico. Tronco de la arteria pulmonar mide 27 mm. Arco aórtico y aorta descendente con placas de ateroma mixta predominantemente blandas, con bordes irregulares de aspecto ulcerado, que determinan estenosis de hasta un 50 % del lumen. Ateromatosis mixta de troncos supraaórticos. No se observa adenopatías mediastínicas. Pared torácica sin lesiones traumáticas ni infiltrativas.
Impresión: Sin evidencia de diseminación torácica del primario conocido. Moderado derrame pericárdico. Leve dilatación de la aurícula izquierda. Calcificaciones de planos valvulares aórtico y mitral. Extensa ateromatosis aortocoronaria y de troncos supraaórticos con presencia de placas ulceradas en arco y aorta descendente según lo descrito. Signos incipientes de enfermedad pulmonar difusa con elementos de fibrosis.